TC de tórax

Descripción de hallazgos:
Vía aérea principal permeable. Escaso enfisema paraseptal de lóbulos superiores. Opacidades en banda de aspecto atelectasico bibasales. Calcificaciones nodulares en el espacio aéreo, en el intersticio periférico y algunas en los trayectos vasculares, de predominio en ambos lóbulos inferiores asociada a densidades reticulares adyacentes. No se observa derrame pleural. No se observa linfonodos mediastínicos aumentados de tamaño. Corazón de tamaño normal. Grandes vasos mediastínicos de trayecto y calibre normal. Extensas placas de ateroma calcificadas en aorta ascendente y descendente, también en arterias coronarias. Imagen de semiluna hiperdensa que rodea a la aorta ascendente y el cayado, con densidad entre 50 y 69 UH.

Impresión:
Imagen en forma de semiluna hiperdensa que rodea a la aorta ascendente y el cayado que puede corresponder a cambios inflamatorios de la pared aórtica. Puede ser útil evaluar con Resonancia Magnética sin uso de contraste. Ateromatosis aortica y coronaria. Los hallazgos descritos en las bases pulmonares pueden corresponder a osificación pulmonar dendriforme idiopática. Leve enfisema paraseptal.